Tomografía computada de tórax

Hallazgos:
Examen técnicamente adecuado, con buena opacificación de la arteria pulmonar y sus ramas. No se observan defectos de llene en el árbol arterial pulmonar compatibles con trombos. Tronco de la arteria pulmonar de 32 mm de diámetro. Cámaras cardiacas de tamaño aumentado, con relación VD/VI < 1. Calcificación de arterias coronarias. No se observa derrame pericardico. Grandes vasos mediastínicos de trayecto y calibre normales. Ateromatosis parcialmente calcificada aórtica. Adenopatías paratraqueales superiores e inferiores y subcarinales de hasta 11 mm. Derrame pleural bilateral, leve a moderado a derecha, mínimo a izquierda. Árbol traqueo-bronquial principal permeable. Pulmones hipoinsuflados. Pequeños focos de opacidades de vidrio esmerilado peribroncovasculares asociadas a engrosamiento septal con patrón en empedrado ubicadas en los segmentos apical y apicoposterior de ambos lóbulos superiores. Leve engrosamiento septal liso difuso asociado a tenues vidrios esmerilados bilaterales. Atelectasias subsergmentarias bibasales mayores a derecha. Esqueleto torácico sin lesiones traumáticas ni infiltrativas evidentes. Nódulos tiroideos derechos calcificados. Hepatomegalia leve

Impresión:
Examen sin evidencias de tromboembolismo pulmonar. Hallazgos indeterminados para neumonía por COVID-19. Signos de edema pulmonar. Aumento de tamaño de cavidades cardiacas Leve a moderado derrame pleural bilateral, mayor a derecha. Dilatación del tronco de la arteria pulmonar. Ateromatosis aortocoronaria. Nódulos tiroideos derechos calcificados. Hepatomegalia